TC de tórax

Hallazgos:
Vía aérea principal permeable, con marcado engrosamiento parietal difuso. No se observa focos de condensación. Engrosamiento del intersticio axial y periférico liso, asociado opacidades parcheadas bilaterales en vidrio esmerilado. Nódulos y masas pulmonares bilaterales, de distintos tamaños, la mayor en el segmento basal posterior del lóbulo inferior derecho de 39 mm, todos sólidos, de distribución aleatoria. Derrame pleural laminar derecho e izquierdo leve. Grandes vasos mediastínicos de calibre conservado. Arteria subclavia derecha aberrante, como variante anatómica. Calcificaciones parietales aórticas. Corazón aumentado de tamaño, no se observa derrame pericárdico. Adenopatía paratraqueal inferior derecha de 19 mm. Otras adenopatías hiliares bilaterales y subcarinales. Marcapasos subcutáneo pectoral izquierdo, con extremos de electrodos en orejuela derecha y tercio apical del VD. Grandes masas renales bilaterales sólidas, con áreas hipodensas. Sin lesiones óseas de aspecto agresivo.

Impresión:
Nódulos y masas pulmonares bilaterales, que pueden ser de origen neoplásico. Adenopatías mediastínicas e hiliares. Compromiso intersticial pulmonar bilateral, que puede corresponder a congestión y/o a linfangitis. Ateromatosis aortocoronaria. Cardiomegalia. Derrame pleural bilateral. Masas renales bilaterales sólidas.